Tomografía computada de tórax
Hallazgos: Árbol traqueo-bronquial principal permeable. Algunas secreciones traqueales. Múltiples focos parcheados de vidrio esmerilado y algunas áreas de relleno alveolar, de distribución periférica, afectando a todos los lóbulos pulmonares con predominio hacia las bases. No se observan nódulos pulmonares sospechosos. No se identifica derrame pleural ni pericárdico. Corazón de tamaño normal. Grandes vasos mediastínicos de calibre conservado. Linfonodos mediastínicos sin características de adenopatías. Esqueleto torácico sin lesiones de aspecto agresivo. Pequeña hernia hiatal por deslizamiento. Disminución difusa de la densidad hepática, compatible con esteatosis.
Impresión diagnóstica: Hallazgos altamente sospechosos de neumonía COVID-19.